TC DE TÓRAX
HALLAZGOS: Medidas de la aorta: Válvula aórtica bicúspide, con velos engrosados y calcificados. La aorta no presenta placas ateromatosas Medidas de la aorta por segmentos Segmento Medida (mm) Anillo valvular aórtico 20 Porción sinusal 33 Unión sino-tubular 30 Aorta ascendente proximal 38 Aorta ascendente distal 28 Arco aórtico 26 Istmo 28 Aorta descendente 22 Aorta infradiafragmática 18,5 Aorta a la altura del tronco celíaco 18,5 Aorta a la altura de la arteria mesentérica superior 17 Aorta a la altura de las arterias renales 16 Aorta infrarrenal 15,5 Tronco de la arteria pulmonar de 22 mm de diámetro. Corazón de tamaño normal. Linfonodos mediastínicos de tamaño normal. Superficies pleurales y pericardio sin alteraciones. Árbol traqueo-bronquial principal permeable. Pulmones adecuadamente insuflados, sin imágenes de condensación ni nódulos sospechosos. Esqueleto torácico sin lesiones. Lesión hepática hipodensa de 12 mm en el segmento IV.
IMPRESIÓN: Válvula aortica bicúspide, con esclerosis calcificada. Mínima ectasia de la aorta ascendente con diámetro máximo de 38 mm.